Antecedentes: Dolor torácico dorsal izquierdo asociado tope inspiratorio, sospecha de tromboembolismo pulmonar.
Hallazgos: Adecuado contraste de la arteria pulmonar y sus ramas. No se observa defectos de llene sugerentes de trombos. Tronco arteria pulmonar de calibre normal. Corazón de tamaño conservado, no se observa derrame pericárdico. Calcificaciones coronarias. Linfonodos mediastínicos normales. Placas de ateroma parcialmente calcificadas parietales en la aorta. No se observa derrame pleural. Ascenso del hemidiafragma izquierdo. Vía aérea principal permeable. No se observa focos de condensación ni nódulos pulmonares sospechosos. Finas bandas atelectásicas basales izquierdas. Esqueleto torácico sin lesiones traumáticas o destructivas.
Impresión: Sin evidencias de tromboembolismo pulmonar. Ateromatosis aortocoronaria.